Tomografía computada de tórax

Antecedentes clínicos:
Hepatocarcinoma multifocal, sospecha de diseminación ósea.

Hallazgos:
Vía aérea principal permeable. Secreciones en el lumen de la tráquea. Leve engrosamiento parietal bronquial difuso. No se observa focos de condensación ni nódulos pulmonares de carácter sospechoso. No se observa derrame pleural. Grandes vasos mediastínicos de calibre conservado. Calcificaciones parietales aórticas. Corazón de tamaño normal. Calcificación del anillo mitral. Mínima cantidad líquido pericárdico. No se observa adenopatías. En ventana ósea no se observa lesiones traumáticas ni destructivas. Leve asimetría del plano muscular intercostal anterior a nivel de la 3º cartílago costal, con mayor volumen a izquierda. Signos de daño hepático crónico asociado a esplenomegalia y moderada ascitis. Colelitiasis. Pequeño nódulo calcificado exofítico renal derecho.

Impresión:
Sin evidencias de diseminación secundaria torácica.